Informe de TC de tórax

Hallazgos:
Árbol traqueo-bronquial principal permeable. Pequeño bronquio traqueal para el segmento apical del lóbulo superior derecho, sin cambios. No se observa focos de condensación ni nódulos sospechosos. Bronquiectasias quísticas aisladas en el segmento superior del lóbulo inferior derecho, sin cambios. Finas densidades lineales basales bilaterales, inespecíficas, sin cambios. Superficies pleurales y pericardio sin alteraciones. No se observan linfonodos mediastínicos aumentados de tamaño. Esqueleto torácico sin lesiones traumáticas ni infiltrativas. Reservorio de quimioterapia en la región pectoral derecha con extremo distal en vena cava superior.

Impresión:
Examen sin evidencia de diseminación intratorácica. Bronquiectasias quísticas aisladas en lóbulo inferior derecho, sin cambios.